TC de tórax
Descripción de hallazgos: Árbol tráqueo-bronquial principal permeable. Bronquio segmentario con contenido con aspecto de secreciones en el segmento posterior del lóbulo superior derecho. Grandes vasos mediastínicos de trayecto y calibre normal. Pulmones bien insuflados, sin imágenes de condensación. Opacidad lineal en el segmento posterior del lóbulo superior derecho. No se observa derrame pleural. No se observa linfonodos mediastínicos aumentados de tamaño. Corazón de tamaño normal.
Impresión: Opacidad lineal de aspecto residual en el lóbulo superior derecho.